Informe de TC de tórax
Hallazgos: Arbol tráqueo bronquial principal permeable. No se observa imágenes de condensación ni derrame pleural. Pequeños nódulos pulmonares sólidos sin cambios. Nódulo en vidrio esmerilado en segmento anterior del lóbulo superior derecho de 11mm sin cambios de tamaño ni densidad significativos. Área de opacidad en vidrio esmerilado en el segmento lingular y basal posterior del LII, asociada a algunas densidades centrolobulillares. Superficies pleurales y pericardio sin alteraciones. Grandes vasos mediastínicos de trayecto y calibre conservados. Corazón de tamaño normal. Linfonodo mediastinicos de tamaño normal, sin cambios. Esqueleto óseo sin alteración.
Impresión: Nódulo pulmonar en vidrio esmerilado persistente en lóbulo superior derecho en el segmento anterior, estable . Por su tamaño y densidad debe considerarse lesión sospechosa. Pequeños nódulos pulmonares sólidos de naturaleza indeterminada estables. Focos de atenuación en vidrio esmerilado en pulmón izquierdo de aparición reciente, posiblemente de naturaleza inflamatoria infecciosa.